TC de tórax

Hallazgos:
Examen técnicamente adecuado, con buena opacificación de la arteria pulmonar y sus ramas. No se observan defectos de llene en el árbol arterial pulmonar compatibles con trombos. Tronco de la arteria pulmonar de 20 mm de diámetro. Cámaras cardiacas de tamaño conservado, con relación VD/VI < 1. Grandes vasos mediastínicos sin alteraciones. Leve ateromatosis cálcica del arco aórtico. Múltiples adenopatías mediastínicas, de hasta 12 mm a nivel subaórtico. También se identifican numerosas adenopatías axilares y cervicales. No se observa derrame pleural ni pericárdico. Cuerpo osificado del receso diafragmático posterior derecho. Árbol traqueo-bronquial principal permeable. Pulmones sin imágenes de condensación ni nódulos sospechosos. Esqueleto torácico sin lesiones evidentes.. Catéter con reservorio en región pectoralizquierda con extremo distal en vena cava superior.

Impresión:
Examen sin evidencias de tromboembolismo pulmonar. Múltiples adenopatías mediastínicas, axilares y cervicales compatibles con diagnóstico de referencia. Leve ateromatosis cálcica del arco aórtico.